INFORME DE TC DE TÓRAX

DESCRIPCIÓN DE HALLAZGOS:
Vía aérea principal permeable, con algunas secreciones en el lumen de la tráquea. Tubo traqueal a 36 mm de la carina. Atelectasia de gran parte del lóbulo inferior izquierdo y parcial del lóbulo inferior derecho. Leve neumotórax bilateral mayor a izquierda. Moderado derrame pleural izquierdo, sin signos de loculación. Derrame laminar a derecha. Drenaje multipropósito en el receso posterior y medial del espacio pleural izquierdo. Grandes vasos mediastínicos de calibre conservado. Extensas calcificaciones parietales aórticas. Corazón de tamaño normal. No se observa derrame pericárdico. Calcificaciones coronarias extensas, con cambios de cirugía revascularización miocárdica. Enfisema de partes blandas cervical inferior, pectoral y escasas burbujas de gas en el mediastino superior, no se observa colecciones. Drenajes subxifoideos, uno pleural izquierdo y dos con extremos en el mediastino anterior. Sonda enteral con extremo distal en el cardias. Catéter yugular derecho con extremo distal en vena cava superior. Alambres de esternotomía bien alineados. No se observa lesiones óseas de carácter agresivo. Contenido hiperdenso vesicular, puede corresponder a barro biliar. Lesiones hipodensas renales bilaterales, la mayor derecha de 6,3 cm, de aspecto quístico.

IMPRESIÓN:
Moderado hidroneumotórax izquierdo y leve derecho. Atelectasia de lóbulos inferiores, mayor a izquierda. Ateromatosis aortocoronaria. Cambios post quirúrgicos mediastínicos. Sonda enteral mal posicionada.